DESCRIPCIÓN DE HALLAZGOS: Vía aérea central principal permeable. No se observan imágenes de condensación ni nódulos pulmonares sospechosos. Opacidad nodular paracisural y poligonal en lóbulo inferior derecho de 5 mm, con las características de un linfonodo intrapulmonar. Imagen hiperdensa apical izquierda (2000 UH), redonda y marginada por densidad partes blandas, posiblemente un cuerpo extraño metálico (tipo perdigón) o menos probable un granuloma. Grandes vasos mediastínicos de calibre y trayecto normales. Corazón de tamaño normal. Calcificaciones en vasos coronarios. Superficies pleurales y pericardio sin alteraciones. No identifico linfonodos mediastínicos aumentados de tamaño. Esqueleto torácico sin lesiones agresivas evidentes. Cambios degenerativos en columna dorsal y articulación manubrio esternal. Imágenes hiperdensas en tercer arco costal y escápula a derecha, con el aspecto de focos de enostosis. Masa hipodensa en cabeza pancreática de aspecto neoplásico.
IMPRESIÓN: Estudio sin evidencia diseminación al tórax de primario conocido. Ateromatosis de vasos coronarios.